TC de tórax
Hallazgos: Árbol tráqueo bronquial principal permeable. Pulmones adecuadamente insuflados, sin imágenes de condensación. Persisten los nódulos pulmonares menores a 3 mm, bilaterales, mayor a derecha, sin cambios significativos respecto a examen previo. Hay persistencias de las pequeñas opacidades en vidrio esmerilado, periféricas del lóbulo inferior derecho, sin cambios. Enfisema paraseptal y centro lobulillar bilateral de predominio basal izquierdo, sin cambios significativos. No se observa derrame pleural ni pericárdico. Grandes vasos mediastinicos sin alteraciones. El tronco de la arteria pulmonar mide 24 mm, la aorta ascendente 38 mm y la descendente 23 mm. Calcificaciones parietales a nivel del arco aórtico y de la aorta descendente. Corazón de tamaño normal. Placas de ateroma calcificados en ramas coronarias. No hay linfonodos mediastínicos aumentados de tamaño. Esófago distal con modificaciones quirúrgicas.
Impresión: Nódulos pulmonares bilaterales de naturaleza indeterminada, sin cambios especto a examen previo. Pequeñas opacidades en vidrio esmerilado, sin cambios. Enfisema pulmonar. Ateromatosis calcificada aórtica y coronaria.